TC de tórax

Hallazgos:
Se logra adecuado contraste a nivel de arteria pulmonar y sus ramas segmentarias. No se identifican defectos de llene endoluminales compatibles con trombos. Arteria pulmonar de calibre normal, mide hasta 32 mm de diámetro maximo. La relación ventrículo derecho - ventrículo izquierdo es menor a 1 y no se observa desviación del tabique interventricular hacia la izquierda. Aorta torácica, troncos arteriales supraaorticos y arteria pulmonar de calibre normales y permeables. Placas ateromatosas cálcica en relación al arco aórtico. Corazón aumentado de tamaño, sin derrame pericardico. Árbol tráqueo-bronquial principal de calibre normal y permeable. Pulmones bien insuflados, sin condensación ni nódulos. Presencia de septos engrosados, con engrosamiento del intersticio axial, asociado a imágenes en vidrio esmerilado y atelectasias redondas bibasales, que impresionan secundarias a compromiso pulmonar por asbesto. Pequeña bula en base derecha de 25 mm. No hay signos de neumotorax. Engrosamiento nodular de la pleura bilateral, asociado a placas calcificadas a este nivel. Leve derrame pleural bilateral. Múltiples adenopatías pretraqueales de hasta 1 3mm, en mediastino anterior alcanzan los 1 2mm,

Impresión:
Examen negativo para TEP. Engrosamiento pleural, asociado a calcificaciones y leve derrame pleural en el contexto de enfemedad por asbesto, con compromiso pulmonar. Adenopatías mediastínicas. Ateromatosis aórtica.